TC de tórax

Descripción de hallazgos:
Traqueal y bronquios principales permeables. Aorta y arteria pulmonar de trayecto y calibre normales. Abundantes placas calcificadas en las paredes aórticas. Calcificaciones en territorio de arterias coronarias. Cámaras cardíacas de tamaño normal. No se observan focos de condensación. No se observa derrame pleural.